INFORME DE TC DE TÓRAX
DESCRIPCIÓN DE HALLAZGOS: Árbol traqueo bronquial principal permeable. Adecuada insuflación pulmonar. No se observan nódulos ni áreas de consolidación. No se observa derrame pleural. Grandes vasos mediastínicos sin alteraciones. Remanente timico en mediastino anterior, normal para la edad de la paciente. Corazón de tamaño normal. No se observa derrame pericárdico. No se observan linfonodos mediastínicos mayores a 10 mm.
IMPRESIÓN DIAGNÓSTICA: Tomografía computada de tórax sin hallazgos de significado patológico.